Informe de TC de tórax

Descripción de hallazgos:
Vía aérea principal permeable. Calcificación difusa de las paredes bronquiales sin cambios. No se identifican focos de condensación ni nódulos sospechosos. Persisten sin cambios significativos el leve retículo subpleural basal bilateral, escasas bronquiectasias y bronquiolectasias por tracción y leve engrosamiento septal, de predominio a derecha. No se identifica derrame pleural ni neumotórax. Grandes vasos mediastínicos de calibre normal. Calcificaciones parietales aórticas. Corazón de tamaño normal. No se identifica derrame pericárdico significativo. Linfonodos mediastínicos y axilares aumentados de tamaño, sin cambios de tamaño. Dilatación del esófago torácico, con contenido líquido. Calcificaciones mamarias bilaterales sin cambios. Acuñamiento del cuerpo vertebral T8, algo mayor que en estudio previo.

Impresión:
No se identifican focos de condensación. Enfermedad pulmonar difusa con mínima fibrosis y dilatación esofágica, posiblemente en contexto de patología de base sin signos de progresión. Ateromatosis aórtica calficada. Acuñamiento del cuerpo vertebral de T8.